TC de tórax

Descripción de hallazgos:
Árbol traqueo-bronquial principal permeable. No se observa imágenes de condensación. Atelectasia subsegmentaria en LSI. Múltiples nódulos bilaterales de distribución aleatoria de hasta 5 mm. Superficies pleurales y pericardio sin alteraciones. Corazón de tamaño normal. Grandes vasos mediastínicos de trayecto y calibre normales. Ateromatosis aórtica, coronaria y de troncos supraaórticos. No se observan linfonodos mediastínicos aumentados de tamaño. Fracturas de costillas 3,4, 5 y 6 derechas antiguas. Fractura compresiva del 9° cuerpo vertebral, con retropulsión de fragmento óseo que impronta el saco dural.

Impresión:
Fracturas costales antiguas y de la 9° vértebra. Ateromatosis aórtica, coronaria y de troncos supraaórticos. Nódulos pulmonares sólidos bilaterales de naturaleza indeterminada.